Informe de TC de tórax

Hallazgos:
Árbol tráqueo-bronquial principal permeable. Grandes vasos mediastínicos de trayecto normal. La arteria pulmonar mide 26 mm, es de mayor calibre que la aorta ascendente. Pulmones bien insuflados, sin imágenes de condensación ni nódulos. Pequeño linfonodo en la cisura menor. No se observa derrame pleural. No se observa linfonodos mediastínicos aumentados de tamaño. Corazón de tamaño normal.

Impresión:
Aumento de calibre de la arteria pulmonar.